Hallazgos:
Árbol traqueobronquial principal permeable. Los nódulos pulmonares del LM, miden como máximo 5 mm, (imagen 97, 106 y 144), el nódulo de similares características en segmento basal lateral del LID, mide 4 mm, (imagen 167), todos sin cambios. En el LII el nódulo de 5 mm de diámetro (imagen 173) y los nódulos subpleurales (imagen 157, 182 y 189), no presentan cambios. No han aparecido otros nódulos. Superficies pleurales y pericardio sin alteraciones. Corazón de tamaño normal. Grandes vasos mediastínicos de trayecto y calibre normales. No se observa linfonodos mediastínicos aumentados de tamaño. Esqueleto torácico sin lesiones de aspecto agresivo.

Impresión:
Nódulos pulmonares conocidos sin cambios.